Hallazgos:
Árbol traqueo-bronquial principal permeable. Pulmones adecuadamente insuflados, sin imágenes de condensación ni nódulos sospechosos. Pequeño nódulo subpleural poligonal en el lóbulo medio, compatible con linfonodo intrapulmonar y otro pequeño nódulo de 3 mm en el segmento basal lateral del lóbulo inferior izquierdo. Superficies pleurales y pericardio sin alteraciones. Corazón de tamaño normal. Calcificaciones coronarias. Grandes vasos mediastínicos de trayecto y calibre normal. No se observan linfonodos mediastínicos aumentados de tamaño. Esqueleto torácico sin lesiones infiltrativas. Secuela de fractura del tercio medio de la clavícula derecha y secuelas de fracturas costales anteriores a izquierda.

Impresión diagnóstica:
Ateromatosis coronaria.